Antecedentes:
Trauma torácico en marzo de 1017.

Hallazgos:
Estenosis de la vena yugular interna izquierda que puede corresponder a secuelas de una trombosis previa. Venas subclavias y troncos braquiocefálicos normales. Arteria pulmonar de calibre conservado, sin defectos de llene que sugieran trombos. El tronco de la arteria pulmonar es de calibre normal. Corazón de tamaño normal. Pericardio normal. Aorta torácica de trayecto y calibre conservado, sin evidencia de lesiones parietales. Troncos supraaórticos permeables y de calibre normales. En el mediastino no se observan colecciones ni procesos expansivos. Tráquea y bronquios permeables. Enfisema pulmonar de predominio paraseptal en las regiones superiores. No se observan focos de condensación. No se observa derrame pleural o neumotórax. Un fractura del extremo anterior de la segunda y tercera costilla derecha adyacente a la unión condrocostal, con signos de consolidación en evolución.

Impresión diagnóstica:
Fracturas costales derechas. Enfisema pulmonar. Estenosis vena yugular interna izquierda.